TC de tórax
Descripción de hallazgos: Tráquea y bronquios principales permeables. Enfisema paraseptal substancial y leve centroacinar, de predominio en ambos lóbulos superiores. Bandas atelectásicas de predominio bibasales. No se observan imágenes de condensación ni nódulos pulmonares sospechosos. Superficies pleurales sin alteraciones. Corazón de tamaño normal. No se identifica derrame pericárdico. La arteria pulmonar mide 23 mm de diámetro. Placas ateromatosas complejas en el arco aórtico y en la aorta descendente, algunas de ellas de superficie irregular. Dilatación de la aorta descendente en el tercio superior con diámetro de hasta 31 mm y en la región inferior cercano al hiato con 33 mm. Placa de ateroma con remodelación positiva en la AC común derecha. Aterosclerosis coronaria. No se observan linfonodos mediastínicos aumentados de tamaño. Hernia diafragmática posterior izquierda con contenido adiposo. Esqueleto torácico sin lesiones traumáticas ni infiltrativas evidentes.
Impresión: Examen negativo para diseminación torácica. Enfisema pulmonar paraseptal substancial y centroacinar. Extensa ateromatosis aórtica. Dilatación aneurismática leve de aorta descendente.